Tomografía computada de tórax

Hallazgos:
Vía aérea principal permeable. No se observa focos de condensación. Persiste sin cambios el nódulo sólido subpleural del segmento basal posterior del lóbulo inferior derecho (imagen 144), mide 9 mm. Los otros pequeños nódulos subpleurales de hasta 3 mm en el lóbulo superior derecho, inespecíficos, tampoco muestran variación. No han aparecido nuevos nódulos. No se observa derrame pleural ni pericárdico. Grandes vasos mediastínicos de calibre normal. Calcificaciones parietales aórticas Corazón de tamaño normal, con calcificaciones en las arterias coronarias. No se identifican adenopatías. Fracturas costales derechas anteriores no desplazadas, con signos de consolidación.

Impresión:
Nódulo pulmonar del lóbulo inferior derecho, sin cambios. Fracturas costales derechas consolidadas. Ateromatosis aortocoronaria.